DESCRIPCIÓN DE HALLAZGOS: Moderada cantidad de gas en el mediastino, más evidente en su aspecto superior, asociado a enfisema de las partes blandas de la regiones cervical, torácica anterior y supraclaviculares en forma bilateral. Leve neumotórax bilateral. Cánula de traqueostomía con extremo distal a 49 mm de la carina. No se observan soluciones de continuidad evidentes de la vía aérea central. Bronquiectasias bilaterales, asociadas a engrosamiento bronquial y pequeñas imágenes de impactación mucosa, sin cambios significativos respecto de estudio previo. Se observa disminución parcial de los múltiples focos de condensación y en vidrio esmerilado bilaterales respecto de estudio previo. Corazón de tamaño normal. Tronco de la arteria pulmonar dilatado, mide 33 mm, similar a examen previo. Aorta de calibre normal, con múltiples placas ateromatosas mixtas. Adenopatías calcificadas paratraqueales e hiliares bilaterales, paraaórticos, prevasculares y periesofágicas, sin cambios. Esqueleto torácico sin lesiones. Sonda enteral ingresando por el esófago, con extremo distal en el duodeno. Se identifican dos días centrales, ambas con extremo distal en la vena cava superior.
IMPRESIÓN: Moderado neumomediastino, asociado a enfisema de partes blandas de la región cervical, torácica y supraclavicular. Leve neumotórax bilateral. Disminución parcial de los múltiples focos de condensación y en vidrio esmerilado bilaterales. Resto sin cambios significativos.